TC de tórax
Descripción de hallazgos: Tráquea y bronquios principales permeables. Pulmones poco insuflados, atelectasias subsegmentarias en ambos lóbulos inferiores, que se revierte parcialmente en posición prono. Leve engrosamiento de los septos interlobulillares, liso, evidentes en lóbulos superiores. Escasas imágenes de impactación mucosa bronquial. Corazón de tamaño normal, calcificación severa arterias coronarias. Calcificación moderada del arco aórtico. Mínimo derrame pericárdico. En el esqueleto torácico se observa alteración difusa caracterizada por pequeñas áreas líticas vertebrales, fracturas costales parcialmente consolidadas de arcos anteriores bilaterales. El tercer arco lateral izquierdo muestra una fractura poco desplazada no consolidada.
Impresión: Atelectasia bibasal. Leve engrosamiento de septos interlobulillares, que puede representar edema intersticial. Alteración difusa del hueso, concordante con antecedente de mieloma, múltiples fracturas costales.